Descripción de hallazgos:
Árbol traqueo-bronquial principal permeable. Tubo endotraqueal bien situado. Focos de condensación y opacidades centrilobulillares en el segmento posterior del LSD y en ambos lóbulos inferiores. Nódulo de 15 mm, con calcificación gruesa, en el segmento apical del LSD, de aspecto benigno. Leve derrame pleural bilateral. Corazón de tamaño normal. No se observa derrame pericárdico. Grandes vasos mediastínicos de trayecto y calibre normales. Ateromatosis cálcica aórtica. No se observan linfonodos mediastínicos aumentados de tamaño. Adenopatías del ligamento gastro-hepático de hasta 10 mm. Acuñamiento anterior del cuerpo vertebral T5.

Impresión:
Focos de condensación en el LSD y en ambos lóbulos inferiores. Leve derrame pleural bilateral. Nódulo pulmonar derecho calcificado, de aspecto benigno. Ateromatosis cálcica aórtica. Acuñamiento anterior del cuerpo vertebral T5.